Informe de TC de tórax
Hallazgos: Respecto de estudio previo ha aumentado de tamaño el foco de consolidación del lóbulo superior izquierdo, así como la región perilesional en vidrio esmerilado, y engrosamiento septal. Persiste un derrame pleural izquierdo de leve cuantía. Derrame pleural laminar derecho. En cuanto al pulmón derecho ha aparecido una opacidad nodular en el segmento basal posterior, de aproximadamente 10 mm, y varias otras de menor tamaño, de distribución preferentemente peribronquial en lóbulo superior derecho, varias de estas lesiones presentan un halo en vidrio esmerilado. Aorta y arteria pulmonar de calibre normales. Corazón de tamaño normal. Mínimo derrame pericárdico.
Impresión diagnóstica: Control de neumonia que muestra aumento de tamaño del foco principal en el lóbulo inferior izquierdo, y aparición de múltiples focos nodulares y con halo en vidrio esmerilado en el campo pulmonar derecho, lo que plantea como primera posibilidad una neumonia multifocal por hongos. Derrame pleural bilateral persistente mayor a izquierda.